Hallazgos:
Árbol traqueo-bronquial principal permeable. Pulmones adecuadamente insuflados, sin imágenes de condensación ni nódulos sospechosos. Pequeños nódulos calcificados de 3 mm en ambos lóbulos inferiores, benignos. Superficies pleurales y pericardio sin alteraciones. Corazón de tamaño normal. Grandes vasos mediastínicos de trayecto y calibre normales. No se observan linfonodos mediastínicos ni axilares aumentados de tamaño. Esqueleto torácico sin lesiones infiltrativas ni traumáticas. Leves cambios degenerativos en columna dorsal. Quiste renal izquierdo.

Impresión diagnóstica:
Examen sin hallazgos significativos.